TOMOGRAFÍA COMPUTADA DE TÓRAX
HALLAZGOS: Se logra adecuado contraste a nivel de arteria pulmonar y ramas segmentarias. No se observan defectos de llene sugerentes de trombos. Arteria pulmonar a nivel de la bifurcación de calibre normal. Cámaras cardiacas de tamaño normal, sin desviación de septo y con relación VD/VI menor a 1. Grandes vasos mediastínicos de trayecto y calibre normal. Árbol tráqueo-bronquial principal permeable. Ascenso del hemidiafragma derecho. Moderado derrame pleural izquierdo sin signos de tabicación, y laminar a derecha. Atelectasia de segmentos basales del LII y banda atelectásica basal derecha. Algunas zonas de atrapamiento aéreo en lóbulo superior izquierdo. Múltiples adenopatías mediastínicas formando un conglomerado de hasta 35 mm a nivel paratraqueal inferior derecho. También se observan adenopatías supraclaviculares bilaterales y axilares izquierdas de hasta 22 mm. Esqueleto toráxico sin lesiones destructivas. Edema de pared torácica.
IMPRESIÓN: Examen sin hallazgos sugerentes de tromboembolismo pulmonar o sobrecarga ventricular derecha. Moderado derrame pleural izquierdo y laminar a derecha. Atelectasia en el LII asociado al derrame. Múltiples adenopatías mediastínicas, supraclaviculares y axilares.